Descripción de hallazgos:
En el territorio vascular pulmonar se observa un defecto de llene en arteria para el segmento anterior del lóbulo superior derecho, compatible con un trombo. El resto del territorio vascular pulmonar no presenta alteraciones. El tronco de la arteria pulmonar mide 32 mm, similar que en estudio anterior. Corazón sin cambios. La relación ventrículo derecho - ventrículo izquierdo es menor de 1. No se observa derrame pericárdico. Aorta torácica de trayecto y calibre conservado. Hernia hiatal por deslizamiento. Persiste derrame pleural bilateral mayor a izquierda y atelectasia pasiva en los lóbulos inferiores asociado al derrame. No se han agregado focos de condensación.

Impresión:
Examen compatible con tromboembolismo pulmonar segmentario, sin evidencias de sobrecarga ventricular derecha. Derrame pleural bilateral y atelectasia pasiva en lóbulos inferiores sin cambios. Hernia hiatal.